TOMOGRAFÍA COMPUTADA DE TÓRAX
HALLAZGOS: Árbol traqueo-bronquial principal permeable. Enfisema paraseptal leve de predominio en lóbulos superiores. No se observan imágenes de condensación. Persisten pequeños nódulos pulmonares del lóbulo superior izquierdo, se mantienen sin cambios significativos (imágenes 110 y 132). No han aparecido nuevos nódulos pulmonares. Corazón de tamaño normal. Grandes vasos mediastínicos de trayecto y calibre normales. No se observan linfonodos mediastínicos mayores a 10 mm. Reservorio de quimioterapia en región pectoral derecha cuyo extremo distal se encuentra en la aurícula derecha. No se observan lesiones óseas destructivas en esqueleto torácico. Resto del estudio sin cambios significativos.
IMPRESIÓN: Nódulos pulmonares sin cambios. Enfisema pulmonar leve.